TC de tórax
Descripción de hallazgos: Árbol traqueo-bronquial principal permeable, con leve engrosamiento parietal bronquial difuso. Opacidades parcheadas en vidrio esmerilado de distribución periférica y en menor medida peribroncovascular, en todos los lóbulos pulmonares, de mayor extensión en lóbulo medio e inferior derecho. No se observan imágenes de condensación ni nódulos sospechosos. Tenue retículo subpleural anterior del lóbulo inferior derecho, inespecífico. Trazas de enfisema centrolobulillar. No se identifica derrame pleural ni neumotórax. Corazón de tamaño normal, sin derrame pericárdico. Calcificaciones coronarias. Grandes vasos mediastínicos de trayecto y calibre normales. Ateromatosis aórtica y de vasos supraaórticos. Adenopatía hiliar derecha de 10 mm. Adenopatías axilares y retropectorales bilaterales de hasta 11 mm de eje corto. Escaso tejido tímico. Hernia hiatal por deslizamiento. Esqueleto torácico sin lesiones de aspecto agresivo.
Impresión: Opacidades en vidrio esmerilado bilaterales de aspecto inflamatorio-infeccioso, con patrón sugerente de neumonía COVID-19. Tenue retículo periférico en el lóbulo inferior derecho, inespecífico. Leve enfisema pulmonar. Adenopatías axilares y retropectorales bilaterales y una pequeña hiliar derecha. Ateromatosis aortocoronaria y supraaórtica. Hernia hiatal.